Tomografía computada de tórax
Hallazgos: Árbol tráqueo-bronquial principal permeable. Grandes vasos mediastínicos de trayecto y calibre normal. Pulmones bien insuflados, sin imágenes de condensación. El lóbulo superior derecho presenta tres pequeños nódulos sólidos de 2 mm. Nódulo calcificado de 4 mm y nódulo de 2 mm en el segmento basal posterior del lóbulo inferior derecho. El lóbulo superior izquierdo tiene dos nódulos sólidos de 2 mm. Nódulo sólido de 8mm en el segmento superior del lóbulo inferior izquierdo. No se observa derrame pleural. No se observa linfonodos mediastínicos aumentados de tamaño. Corazón de tamaño normal. Placas ateromatosas calcificadas en aorta y arterias coronarias. Tiroides aumentada de tamaño en forma difusa, y el lóbulo izquierdo tiene un nódulo de 27 mm.
Impresión diagnóstica: Nódulos sólidos en ambos lóbulos superiores y segmento superior del LII de origen indeterminado. Bocio multinodular. Ateromatosis cálcica de la aorta y arterias coronarias.